Tomografía computada de tórax
Hallazgos: Tráquea y bronquios principales permeables. Estructuras vasculares mediastínicas de trayecto y calibre normales. No se observa linfonodos mediastínicos aumentados de tamaño. Escasas imágenes de enfisema centrolobulillar. Corazón de tamaño normal. Pericardio fino. Pequeños nódulos con densidad en vidrio esmerilado de 6 mm diámetro en el segmento posterior de lóbulo superior derecho (imagen 77) y segmento basal anteromedial del LII izquierdo (imagen 177).
Impresión: Enfisema centrolobulillar leve. Pequeños nódulos pulmonares sub sólidos de naturaleza indeterminada.